Informe de TC de tórax

Hallazgos:
Se compara con tomografía computada previa del 15/04/17. Se han retirado los drenajes pleurales. Derrame pleural izquierdo de leve a moderada cuantía, discretamente mayor con respecto a examen previo. Persiste el neumotórax de moderada cuantía a derecha, con pequeños lóculos residuales de derrame anterior y en el seno costofrénico posterior, con burbujas aéreas en su espesor . Bandas atelectásicas en el lóbulo inferior derecho Tráquea y bronquios principales permeables. Sonda transesofágica. Drenajes en mediastino inferior. No se observa colecciones en mediastino. Enfisema partes blandas de torácica derecha. Resto sin cambios.